Informe de TC de tórax

Hallazgos:
Vía aérea principal permeable. No se identifican focos de condensación. Pequeño nódulo de 6 mm en el segmento apicoposterior del lóbulo superior izquierdo (imagen 37) y otro de 6 mm en el mismo lóbulo (imagen 43). Pequeño nódulo de 2 mm en segmento basal posterior del lóbulo inferior izquierdo (imagen 207). No se observa derrame pleural ni neumotórax. Superficies pleurales y pericardio sin alteraciones. Corazón de tamaño normal. Grandes vasos mediastínicos de calibre y trayecto normales. No se observa linfonodos mediastínicos aumentada de tamaño. Esqueleto torácico sin lesiones traumáticas ni infiltrativas evidentes.

Impresión:
Pequeñas nódulos pulmonares de naturaleza indeterminada.